Informe de TC de tórax

Hallazgos:
Árbol traqueo-bronquial principal permeable, con tubo endotraqueal ubicado a 17 mm de la carina. Pulmones parcialmente insuflados. Condensaciones-atelectasicas de los segmentos superior, posterior y lateral de ambos lóbulos inferiores. Nódulo parcialmente calcificado paracisural en el LII, que mide 5 mm. Bandas atelectasicas subsegmentarias del LSD. Superficies pleurales y pericardio sin alteraciones. Corazón de tamaño normal. Grandes vasos mediastínicos de trayecto y calibre normales. Ateromatosis parietal calcica del arco aortico. No se observan linfonodos mediastínicos aumentados de tamaño. Esqueleto torácico sin lesiones. Incidentalmente se observa el hígado de tamaño conservado, de bordes nodulares y con aumento del lóbulo caudado. Vesícula parcialmente distendida, con contenido hiperdenso en su porción declive, sugerente de litiasis.

Impresión:
Condensaciones-atelectasicas de ambos lobulos inferiors, segun lo descrito. Nódulo parcialmente calcificado paracisural en el LII. Bandas atelectasicas subsegmentarias del LSD. Ateromatosis parietal calcica del arco aortico. Signos de daño hepático clónico. Colelitiasis.